Hallazgos: Árbol traqueo-bronquial principal permeable. Pulmones adecuadamente insuflados, sin imágenes de condensación ni nódulos sospechosos. Superficies pleurales y pericardio sin alteraciones. Corazón de tamaño normal. Ateromatosis de arterias coronarias. Prótesis mitral. Grandes vasos mediastínicos de trayecto y calibre normales. Ateromatosis aortica. No se observan linfonodos mediastínicos aumentados de tamaño. Esqueleto torácico sin lesiones traumáticas ni infiltrativas evidentes. Espondilosis dorsal.
Impresión: Ateromatosis aortica y arterias coronarias. Espondilosis dorsal.